Hallazgos: Línea venosa en vena cava superior. Neumotórax bilateral de moderada cuantía. Neumomediastino. Derrame pleural bilateral laminar. Condensación de ambos lóbulos inferiores periféricos, posiblemente por atelectasia pasiva. Cambios postquirúrgicos (revascularización miocárdica). Abundante enfisema subcutáneo.